INFORME DE TC DE TÓRAX

DESCRIPCIÓN DE HALLAZGOS:
Árbol tráqueo-bronquial derecho permeable. Grandes vasos mediastínicos de trayecto y calibre normales. Aorta ascendente mide 28 mm, y su porción descendente alcanza los 23 mm. El tronco de la arteria pulmonar mide 23 mm. Pulmón derecho bien insuflado, sin imágenes de condensación ni nódulos. Atelectasia pasiva de segmentos basales de LII y segmento lingular de LSI. Moderado a severo derrame pleural izquierdo, sin áreas categóricas de encapsulamiento, presenta un área engrosada hacia posterior que podría corresponder a engrosamiento de hoja pleural o componente hemático, se sugiere caracterizar con contraste ev. No se observa linfonodos mediastínicos aumentados de tamaño. Corazón de tamaño normal. Elementos de revascularizacion coronarios. Electrodos de estimulación epicardica Suturas de esternotomía continuas. Solución de continuidad de pared torácica pre-esternal. Fina lamina de líquido retroesternal, con escasas burbujas de gas.

IMPRESIÓN:
Atelectasia de Lobulo inferior izquierdo asociada a derrame pleural de moderada a severa cuantia. Signos de toracotomia y cirugia de revascularizacion coronaria.